TC de tórax

Hallazgos:
Árbol traqueobronquial permeable. Opacidades pleuropulmonares bilaterales de predominio en lóbulos superiores, sin cambios significativos respecto a estudio previo No se observa nódulos sospechosos. Nódulo triangular alargado adosado un vaso en lóbulo medio, de 4 mm (imagen 163). No se observa focos de condensación ni derrame pleural. Corazón de tamaño normal. Pericardio sin alteraciones. Grandes vasos mediastínicos sin alteraciones. No se observan linfonodos mediastínicos aumentados de tamaño. Espondilosis dorsal leve. Lesión esclerótica en T2, sin cambios. No se observan lesiones infiltrativas. Reservorio de quimioterapia en plano subcutáneo torácico derecho, con extremo distal en vena cava superior.

Impresión:
Sin evidencia de diseminación torácica. Pequeño nódulo con aspecto de linfonodo en lóbulo medio, sin cambios. Alteración pulmonar descrita es sugerente de fibroelastosis, y no ha variado con respecto a estudio precedente.